Tomografía computada de tórax
Antecedentes clínicos: Neumonía. Obs derrame pleural.
Hallazgos: Tubo traqueal bien situado. Extensos focos de condensación que comprometen casi completamente los lóbulos inferiores, el lóbulo medio y segmento lingular, con broncograma,aéreo, asociado a aumento atenuación en vidrio esmerilado adyacente. No se observan imágenes sugerentes de cavitación o necrosis en este estudio sin contraste. Derrame pleural marginal bilateral. Leve engrosamiento de septos interlobulillares en la regiones superiores. Aorta torácica de calibre normal. Aumento calibre de la arteria pulmonar, mide 34 mm. Corazón de tamaño normal. Calcificaciones en el anillo la válvula mitral. Calcificaciones parietales aórticas y en arterias coronarias. Leve derrame pericárdico. No se observan adenopatías mediastínicas o hiliares. Estructura ósea sin lesiones destructivas.
Impresión diagnóstica: Hallazgos compatibles con neumonía multilobar. Derrame pleural marginal bilateral. Leve derrame pericárdico. Aumento de calibre de la arteria pulmonar.